TC de tórax
Hallazgos: Vía aérea central permeable, con algunas imágenes sugerentes de secreciones en el lumen del bronquio fuente derecho. No se observa focos de condensación. Persisten múltiples nódulos pulmonares sólidos bilaterales, varios de ellos cavitados, el de mayor tamaño subpleural en segmento posterior del lóbulo superior izquierdo, de 17 mm y que, en comparación con examen previo, la mayoría ha disminuido de tamaño. Nódulo pulmonar mixto con predominio de vidrio esmerilado de 13 mm en segmento posterior del lóbulo superior derecho sin cambios. No se observa derrame pleural ni neumotórax. Grandes vasos mediastínicos de trayecto y calibre normales. Corazón de tamaño normal. No se observa derrame pericárdico. Calcificaciones de arterias coronarias y en planos valvulares mitral y aórtico. Linfonodos periesofágicos de hasta 12 mm. Glándula tiroides aumentada de tamaño con nódulos hipodensos, algunos de ellos con calcificaciones difusas. Esófago distendido, con stent metálico en región de la unión esofagogástrica, en relación con engrosamiento parietal. Aumento de tamaño de la glándula tiroides, con algunos nódulos hipodensos parcialmente calcificados. Fracturas costales derechas de aspecto antiguo.
Impresión: Nódulos pulmonares bilaterales compatibles con implantes secundarios, de menor tamaño respecto a examen previo. Engrosamiento parietal neoplásico gástrico y de esófago distal, con adenopatías regionales y endoprótesis bien situada. Bocio nodular. Ateromatosis cálcica de arterias coronarias.